Hallazgos: Nódulo de 4 mm de diámetro en el segmento basal anterior del lóbulo inferior derecho, sin cambios. Nódulo calcificado de aspecto residual en el segmento anterior del lóbulo superior derecho. Imágenes lineales de aspecto cicatricial en ambos lóbulos inferiores y lóbulo superior izquierdo. Enfisema paraseptal y centrolobulillar. Foco de condensación periférico en el segmento basal lateral del lóbulo inferior izquierdo asociada a gruesa placa pleural calcificada, en relación al cual se incurvan algunas estructuras broncovasculares. No presenta variaciones con respecto a control tomográfico previo. Engrosamientos pleurales nodulares y en placa en el hemitorax izquierdo, algunos calcificados, sin cambios. Árbol traqueobronquial principal permeable. No se observa linfonodos mediastínicos aumentados de tamaño. Corazón de tamaño normal. Calcificaciones parietales aorticas y en arterias coronarias.